Tomografía computada de tórax

Hallazgos:
Árbol traqueo-bronquial principal permeable. Leve dilatación bronquial izquierda, mayor en la língula. Pulmones adecuadamente insuflados, sin imágenes de condensación. Pequeños nódulos calcificados en el segmento posterior del lóbulo superior derecho, benignos. No se observa nódulos sospechosos. Superficies pleurales y pericardio sin alteraciones. Corazón de tamaño normal. Grandes vasos mediastínicos de trayecto y calibre normales. Ateromatosis marginal aórtica. No se observa linfonodos mediastínicos aumentados de tamaño. Esqueleto torácico sin lesiones traumáticas ni infiltrativas evidentes. Hemangioma del cuerpo vertebral T12. Dilatación de la vía biliar intrahepática central y extrahepática hasta 9 mm, afinándose hacia distal. Pequeñas calcificaciones esplénicas.

Impresión:
Escasas bronquiectasias izquierdas. Ateromatosis aórtica.